Tomografía computada de tórax

Descripción de hallazgos:
Vía aérea principal permeable con leve engrosamiento parietal. Enfisema de predominio paraseptal en lóbulos superiores, mayor a derecha, asociado a engrosamiento septal subpleural. Extensas áreas de aumento de atenuación en vidrio esmerilado de distribución en parche que compromete que predomina en las regiones medias e inferiores. Retículo subpleural y peribroncovascular con gradiente apico basal, asociado a quistes y bronquiectasias por tracción bilaterales de predominio en tercio medio e inferior. En el LID se observa un foco de mayor densidad y contornos algo convexos. Nódulo sólido de 4 mm en segmento posterior de lóbulo superior derecho (imagen 47, serie 1). Nódulo sólido de 5 mm en segmento basal lateral de lóbulo inferior izquierdo (imagen 93, serie 1). Leve engrosamiento pleural apical bilateral que impresiona residual. Pericardio sin alteraciones. Corazón de tamaño normal. Grandes vasos mediastínicos de trayecto y calibre normales. Adenopatías mediastínicas e hilares bilaterales, de hasta 16 mm, de mayor tamaño a derecha. Tiroides de aspecto normal. Esqueleto torácico sin lesiones traumáticas ni infiltrativas evidentes.

Impresión:
Enfisema pulmonar. Signos de enfermedad pulmonar intersticial con elementos de fibrosis, inconsistente con UIP (predominio del vidrio esmerilado), cuyo patrón es compatible con una neumonia intersticial descamativa (DIP). Foco de vidrio esmerilado de mayor densidad en el LID de naturaleza no precisada. Puede estar en el contexto de su enfermedad intersticial o corresponder a una lesión de otra naturaleza como un neumonia organizada o eventuamente neoplásica. Se sugiere considerar estudio histológico. Adenopatías hiliares y mediastínicas. Nódulos pulmonares pequeños de aspecto indeterminado.